Tomografía computada de tórax

Descripción de hallazgos:
Tubo traqueo bronquial principal permeable. Tenue opacidad difusa en vidrio esmerilado del lóbulo superior derecho asociado a algunas áreas de condensación de predominio subpleural. Pequeños nodulos pulmonares bilaterales menores de 3 mm de diámetro, de aspecto inespecifico. Derrame pleural derecho laminar. Bandas atelectásicas subsegmentarias bibasales. Linfonodo paratraqueal inferior derecho discretamente aumentado de tamaño (13 mm en el eje menor). Corazón de tamaño normal. Pericardio sin alteraciones. Grandes vasos mediastínicos de trayecto y calibre normales. Ateromatosis calcificada de arterias aorta, ramas supraaórticas y coronarias. Hernia hiatal por deslizamiento. Esqueleto torácico sin lesiones destructivas.

Impresión:
Opacidades en lóbulo superior derecho que pudiera estar en contexto de cuadro infeccioso. Pequeño derrame pleural derecho. Ateromatosis aorto coronaria. Hernia hiatal por deslizamiento.